TC de tórax

Hallazgos:
Árbol traqueobronquial principal permeable. Atelectasia casi completa del lóbulo inferior izquierdo y subsegmentarias en segmentos basales del lóbulo inferior derecho. Derrame pleural bilateral moderado, de leve mayor cuantía que estudio anterior. Mínimo derrame pericárdico. No se observa foco de condensación. No se observan nódulos pulmonares mayores de 3 mm. Corazón de tamaño aumentado. Grandes vasos mediastínicos de trayecto y calibre conservados. Tronco de la arteria pulmonar mide 28mm. Escasas placas ateromatosas aórticas. Adenopatía hiliares bilaterales de hasta 12 mm y subcarinal de 11 mm. Linfonodos mediastínicos, menores de 10 mm. Esqueleto torácico sin lesiones de aspecto infiltrativo ni destructivas evidentes. Resto sin cambios.

Impresión:
Derrame pleural bilateral moderado de leve mayor cuantía, con atelectasia casi completa lobar inferior izquierda y subsegmentarias en segmentos basales del LID. Mínimo derrame pericárdico. Adenopatía hiliares bilaterales, de menor tamaño respecto a control previo.